TC de tórax
Descripción de hallazgos: Escasa cuantía de secreciones en el lumen traqueal. Bandas lineales de aspecto atelectásico en los lóbulos pulmonares inferiores. Pequeños granulomas calcificados en ambos lóbulos superiores. No se observan focos de condensación ni signos de enfermedad intersticial. Grandes vasos de configuración y calibre normal. Corazón de tamaño conservado. No se observan linfonodos hiliares o mediastínicos aumentados de tamaño. Superficies pleurales normales.